Informe de TC de tórax
Hallazgos: Árbol tráqueo-bronquial principal permeable. Grandes vasos mediastínicos de trayecto y calibre normal. Pulmones bien insuflados, sin imágenes de condensación ni nódulos. No se observa derrame pleural. No se observa linfonodos hiliares y mediastínicos aumentados de tamaño. Linfonodos cervicales inferiores derechos aumentados de tamaño. Corazón de tamaño normal.
Impresión: Adenopatías cervicales